Informe de TC de tórax
Descripción de hallazgos: Examen técnicamente adecuado, con buena opacificación de la arteria pulmonar y sus ramas. No se observan defectos de llene en el árbol arterial pulmonar compatibles con trombos. Tronco de la arteria pulmonar de 22 mm de diámetro, normal. Cámaras cardiacas de tamaño conservado, con relación VD/VI < 1. Aorta de calibre normal. No se observa adenopatías mediastínicas. Linfonodos paraesofágicos inferiores cercanos al cardias de hasta 4 mm. Engrosamiento pleural basal posteromedial derecho, en el 10° espacio intercostal, de 8 x 33 mm en el eje axial. Superficies pleurales y pericardio sin alteraciones. Árbol traqueo-bronquial principal permeable, de paredes levemente engrosadas. Leve enfisema paraseptal en el LID, en relación a focos de exostosis vertebral. Atelectasias subsegmentarias bibasales y en la língula. No se observa imágenes de condensación ni nódulos sospechosos. Fractura antigua en el 5° arco costal derecho, con signos de remodelación. Foco de enostosis en el 5° arco costal izquierdo. Nódulo mamario izquierdo de 25 x 22 mm en el eje axial.
Impresión: Examen sin evidencias de tromboembolismo pulmonar. Engrosamiento focal pleural basal derecho, indeterminado. Leve enfisema pulmonar. Atelectasias subsegmentarias bibasales y en la língula. Fractura antigua en el 5° arco costal derecho Nódulo mamario izquierdo. Se sugiere estudio dirigido.